TC DE TÓRAX

DESCRIPCIÓN DE HALLAZGOS:
Tráquea y bronquios principales de calibre conservado y permeables. Arco aórtico y vasos supraaórticos, de calibre y trayecto conservado, permeables. Cavidades cardiacas sin alteraciones. No se observa derrame pericárdico. No se observan adenopatías mediastínicas. Derrame pleural izquierdo de moderada cuantia, con componente intracisural. Atelectasia pasiva del segmento basal posterior del LII. No se observa focos de condensación ni masas. Elementos de fijación dorsales bajos con tornillos interpedunculares en D11. Signos de fracturas antiguas costales izquierdas.

IMPRESIÓN DIAGNÓSTICA:
Derrame pleural izquierdo. Atelectasia pasiva segmentaria del lóbulo iinferior izquierdo.